TC de tórax

Hallazgos:
Árbol traqueobronquial principal permeable. No se observa foco de condensación. Estabilidad del nódulo sólido de 3 mm en lóbulo superior izquierdo (imagen 131). No se observan otros nódulos pulmonares. No hay derrame pleural. Corazón de tamaño normal. Superficie pericárdica sin alteraciones. Grandes vasos mediastínicos de calibre conservados. No se observa adenopatías mediastínicas. En el esqueleto torácico no se observan lesiones óseas destructivas. Prótesis metálica humeral izquierda.

Impresión:
Estabilidad del nódulo sólido pulmonar izquierdo. Resto sin cambios.